INFORME DE TC DE TÓRAX
HALLAZGOS: Vía aérea principal permeable. Nódulos pulmonares bilaterales sin cambios significativos respecto a examen previo. El de mayor tamaño en segmento basal posterior del lóbulo inferior derecho y mide 12 mm (imagen 124). No hay aparición de nuevos nódulos. Atelectásicas subsegmentarias bibasales. No se observan focos de condensación. Superficies pleurales sin alteraciones. Corazón de tamaño normal. Pericardio sin alteraciones. Grandes vasos mediastínicos de calibre y trayecto habitual. Placas de ateroma calcificadas en arco aórtico, aorta descendente y vasos supraaórticos. No se observan linfonodos mediastínicos ni hiliares mayores a 10 mm. Hernia hiatal. Dilatación esofágica con contenido líquido en su lumen. Hernia diafragmática posterior derecha con contenido adiposo. Nódulos tiroideos sin cambios. Esqueleto torácico sin evidencias de lesiones infiltrativas. Reservorio de quimioterapia en región pectoral derecha, con extremo distal en aurícula derecha.
IMPRESIÓN DIAGNÓSTICA: Nódulos pulmonares bilaterales, sin cambios significativos respecto a examen previo.